HALLAZGOS:
Árbol traqueo bronquial principal permeable. Leve dilatacion de aorta torácica. Resto de grandes vasos mediastínicos de calibre y trayecto normal. Leve engrosamiento parietal de bronquios segmentarios y subsegmentarios bilateral, de predominio en lóbulos inferiores. Nódulo sólido de 7 mm en el segmento anterior del LSI (imagen 193). No se observa derrame pleural. Adenopatía mediastínica precarinal y subcarinal de 13 mm e hiliares bilaterales de hasta 15 mm. Corazón de tamaño normal. Fractura en la plataforma superior de L1 e inferior de L2 por osteopenia.

IMPRESIÓN DIAGNÓSTICA:
Adenopatías mediastínicas e hiliares Pequeño nódulo de naturaleza indeterminada en el LSI.